Informe de TC de tórax
Hallazgos: Aorta ascendente con dilatación aneurismática de hasta 48 mm de diámetro ántero-posterior, sin signos de complicación. En raíz aórtica de calibre conservado. Válvula aórtica bicúspide por fusión de los senos coronarianos, con cambios degenerativos, sin estenosis de relevancia. Las medidas de la aorta son las siguientes: Región sinusal: 34 mm. Unión sino tubular: 34 mm. Ascendente: 48 mm. Ascendente distal: 38 mm. Cayado: 27 mm. Descendente: 26 mm. Troncos supraaórticos permeables y calibre conservado. Nacimiento desde el arco aórtico de la arteria vertebral izquierda. Corazón de tamaño normal. Ateromatosis coronaria. Stents coronarios. No se observa derrame pericárdico. Vía aérea principal permeable, con escasas secreciones traqueales inferiores. Tenue opacidad en vidrio esmerilado, inespecífico, y banda atelectásica en el segmento basal posterior del lóbulo inferior derecho. No se observan focos de condensación ni nódulos mayores de 5 mm. No se identifica derrame pleural. No se observan adenopatías. Linfonodo paratraqueal superior izquierdo de 9 mm. No se identifican lesiones óseas de aspecto agresivo. Tiroides aumentada de tamaño, con nódulos de hasta 17 mm a izquierda. Hígado de forma y tamaño normales, con leve aumento de su densidad. No se observan lesiones focales. Riñones de tamaño normal, con cicatrices renales a izquierda. Quistes peripiélicos bilaterales. Imagen nodular de 8 mm en el tercio medio del riñón izquierdo, sin diseminación local, y quistes renales bilaterales.
Impresión: Dilatación aneurismática de la aorta ascendente, sin signos de complicación. Válvula aórtica bicúspide. Ateromatosis aortocoronaria y de vasos supraaórticos.